TC de tórax

Descripción de hallazgos:
Árbol traqueo-bronquial principal permeable. Pulmones adecuadamente insuflados .En el segmento lingular opacidades nodulares centrolobulillares mal definidas en vidrio esmerilado. Nódulo solido en la língula de 4 mm (imagen 73/147) Pequeñas bandas atelectasicas bibasales. No se observa focos de condensación Superficies pleurales y pericardio sin alteraciones. Corazón de tamaño normal. Grandes vasos mediastínicos de trayecto y calibre normales. Linfonodo hilar izquierdo de 10 mm de diámetro menor y algunos linfonodos mediastinicos menores de 10 mm Esqueleto torácico sin lesiones traumáticas ni infiltrativas evidentes. Aumento de volumen y densidad de partes blandas asociado a cambios postquirúrgicos en la región cervical anterior asociados a clips quirúrgicos y tubo de drenaje con extremo en cara lateral izquierda de cuello Clips quirúrgico en lecho vesicular

Impresión:
Los hallazgos descritos en relación a la língula que podrían corresponder un proceso inflamatorio Nódulo pulmonar lingular de naturaleza indeterminada Cambios post quirúrgicos en la región cervical anterior Adenopatía hilar izquierda de naturaleza indeterminada